Informe de TC de tórax
Hallazgos: Árbol traqueo-bronquial principal permeable. Pulmones adecuadamente insuflados. No se identifican focos de condensación. Masa de densidad de partes blandas, homogénea, bien delimitada, ubicada en el mediastino anterior, adyacente a la aorta ascendente separada por un plano graso de clivaje, de 2.9 x 1.7 x 3.9 cm de diámetros transverso, antero-posterior y longitudinal respectivamente , no presenta contenido adiposo ni calcificaciones, presenta alta densidad espontánea, y realza moderadamente en forma homogénea con el medio de contraste. Superficies pleurales y pericardio sin alteraciones. Corazón de tamaño normal. Grandes vasos mediastínicos de trayecto y calibre normales. No se observan linfonodos mediastínicos aumentados de tamaño. No se observa lesiones óseas de tipo destructivas. Cambios degenerativos de la columna dorsal.
Impresión: Masa del mediastino superior y anterior según lo descrito, que impresiona corresponder a un timoma , sin evidencia de agresividad local.